Hallazgos: Examen técnicamente adecuado, con buena opacificación de la arteria pulmonar y sus ramas. Se observan defectos de llene central en el árbol arterial pulmonar compatibles con trombos, que compromete a derecha la rama del lóbulo superior, lóbulo medio e inferior y a izquierda comprometen la rama del segmento anterior del lóbulo superior, lígula y lóbulo inferior. Tronco de la arteria pulmonar de 25 mm de diámetro. Grandes vasos mediastínicos sin alteraciones. Cámaras cardiacas de tamaño conservado, con relación VD/VI < 1. Árbol traqueo-bronquial principal permeable. Pulmones adecuadamente insuflados. Densidad periférica de 29 mm en el segmento basal lateral del lóbulo inferior derecho. Superficies pleurales y pericardio sin alteraciones. No se observan linfonodos mediastínicos aumentados de tamaño. Esqueleto torácico sin lesiones traumáticas ni infiltrativas evidentes.
Impresión diagnóstica: Tromboembolismo pulmonar agudo bilateral, multisegmentario, sin signos de sobrecarga ventricular. Densidad periférica del lóbulo inferior derecho, puede corresponder a área infartada versus nódulo. Controlar.